TOMOGRAFÍA COMPUTADA DE TÓRAX
HALLAZGOS: Examen técnicamente adecuado, con buena opacificación de la arteria pulmonar y sus ramas. No se observan defectos de llene endoluminales en el árbol arterial pulmonar compatibles con trombos. Aorta ascendente de 20 mm de diámetro, aorta descendente de 17 mm de diámetro, tronco de la arteria pulmonar de 23 mm de diámetro. Todos los valores en rango normal. Corazón de tamaño normal. Linfonodos mediastínicos de tamaño normal. Superficies pleurales y pericardio sin alteraciones. Árbol tráqueo-bronquial principal permeable. Condensaciones atelectásicas en ambos lóbulos inferiores y en el lóbulo medio. Tubo de traqueostomía adecuadamente posicionado. Sonda enteral avanzada hacia el abdomen. Barras de fijación interna con tornillos transpediculares en columna dorsal.
IMPRESIÓN DIAGNÓSTICA: Examen negativo para TEP.